INFORME DE TC DE TÓRAX

DESCRIPCIÓN DE HALLAZGOS:
Árbol traqueo-bronquial principal permeable. Algunos nodulillos centrolobulillares en el lóbulo superior derecho, que pueden traducir fenómenos de bronquiolitis respiratoria en relación con hábito tabáquico. Tenue nódulo en vidrio esmerilado de 6 mm en el segmento anterior de lóbulo superior izquierdo (imagen 117, serie 1). Retículo intralobulillar y vidrio esmerilado en el lóbulo inferior derecho en relación a cambios degenerativos de la columna dorsal. Pulmones sin imágenes de condensación. Superficies pleurales y pericardio sin alteraciones. Corazón de tamaño normal. La aorta ascendente mide 40 mm. Discreta ateromatosis cálcica aórtica y de vasos supraaórticos. No se observa linfonodos mediastínicos aumentados de tamaño. Algunos linfonodos hiliares derechos calcificados. Esqueleto torácico sin lesiones traumáticas ni infiltrativas evidentes.

IMPRESIÓN:
Pequeño nódulo en vidrio esmerilado en el lóbulo superior izquierdo de naturaleza indeterminada. Se sugiere controlar en 3 meses. Leve dilatación de aorta ascendente. Ateromatosis aórtica y de vasos supraaórticos.